TOMOGRAFÍA COMPUTADA DE TÓRAX

HALLAZGOS:
Arbol tráqueo-bronquial principal permeable, con contenido hipodenso en la tráquea. Derrame pleural bilateral en moderada cuantía, con densidad de líquido. Atelectasia y condensación parcial de los lóbulos inferiores. Áreas nodulares de relleno alveolar en lóbulo medio, língula y lóbulos inferiores. Opacidades en vidrio esmerilado parcheadas, predominantemente en los lóbulos superiores. Nódulo sólido de 12 mm apical derecho. Bronquiolectasias por tracción y opacidades reticulares bilaterales de distribución periférica. No se observa panal. Mínimo engrosamiento septal bilateral. Corazón de tamaño normal. No se observa derrame pericárdico. Grandes vasos mediastínicos de trayecto y calibre normales. Ateromatosis calcificada de aorta y sus ramas supraaórticas y coronarias. Linfonodos mediastínicos, todos menores de 10 mm. Fractura angulada del tercio superior del cuerpo esternal. Sonda enteral con extremo en abdomen, discurriendo por esófago, el cual se encuentra dilatado y con abundante contenido hidroaéreo. Catéter yugular derecho con extremo en vena cava superior.

IMPRESIÓN:
Derrame pleural bilateral moderado. Atelectasia y condensación parcial de lóbulos inferiores. Focos de relleno alveolar bilaterales. Opacidades en vidrio esmerilado bilaterales, que podrían corresponder a cuadro inflamatorio o a edema. Signos de fibrosis pulmonar. Nódulo pulmonar apical derecho de aspecto indeterminado. Ateromatosis aorto-coronaria.